HALLAZGOS: No se encontró lesiones óseas en las costillas. En particular, no se observa alteraciones a nivel de la 6° unión costovertebral izquierda. Se observa múltiples imágenes osteolíticas vertebrales, una a nivel del aspecto lateral izquierdo de la 4° vértebra dorsal muestra compromiso de la cortical, el resto de las lesiones presentan trabéculas internas, y no presentan destrucción de la cortical adyacente. En el parénquima pulmonar no se encontró masas pulmonares. En el mediastino se observa algunos linfonodos aumentados de tamaño en ubicación paratraqueal inferior derecha, hasta 10 mm de diámetro menor. No se ve derrame pleural. Grandes vasos mediastinicos de calibre y trayecto normal.
IMPRESIÓN: Múltiples lesiones de aspecto líticas vertebrales, por su aspecto podrían corresponder a localizaciones secundarias o a hemangiomas, se sugiere caracterizar con RM de columna dorsal. Linfonodos mediastínicos aumentados de tamaño.